Tomografía computada de tórax

Hallazgos:
Examen técnicamente adecuado, con buena opacificación de la arteria pulmonar y sus ramas. No se observan defectos de general el arterial pulmonar compatibles con trombos. Tronco de la arteria pulmonar mide 22 mm. Corazón aumentado de tamaño, con relación VD/VI menor a 1. Grandes vasos mediastínicos de calibre normal. Placas de ateroma calcificadas en la aorta torácica. No se observan linfonodos mediastínicos aumentados de tamaño. Superficies pleurales y pericardio sin alteraciones. Se ha retirado el tubo traqueal. Árbol traqueo-bronquial principal permeable. Pequeño engrosamiento nodular de la cuerda vocal derecha, inespecífico ¿post intubación? Se han resuelto los focos de condensación-atelectasia de los segmentos basales de ambos lóbulos inferiores, actualmente solo se observan bandas atelectásicas subsegmentarias bibasales y en la língula. Nódulos sólidos de 6 mm en el segmento medial del lóbulo medio (imagen 169) y de 3 mm en el segmento apical del LSD (imagen 67), sin cambios. No se observan lesiones óseas de aspecto infiltrativo. Fracturas costales antiguas bilaterales. Lesión renal izquierda con densidad líquida, con el aspecto de un quiste.

Impresión:
Examen sin evidencia de tromboembolismo pulmonar. Bandas atelectásicas subsegmentarias bibasales y de la língula. Nódulos pulmonares derechos sin cambios, inespecíficos. Engrosamiento nodular de la cuerda vocal derecha, que se sugiere controlar. Cardiomegalia. Ateromatosis aórtica.